INFORME DE TC DE TÓRAX
HALLAZGOS: Traquea de calibre normal con tubo endotraqueal bien situado Múltiples adenopatías mediastínicas paratraqueales, en ventana aorto pulmonar, hiliares, axilares y en segmentos visibles del retroperitoneo. A nivel subcarinal conforman un conglomerado, que se extiende al hilio izquierdo determinando estenosis relativa de la rama interlobar de la arteria pulmonar. Arteria pulmonar permeable al igual que sus ramas principales sin evidencias de TEP. Dilatación del tronco hasta 33 mm., sugerente de hipertensión pulmonar. Aorta permeable Corazón de tamaño normal Campos pulmonares moderadamente expandidos con atelectasias basales bilateral, en relación a derrame pleural de mayor cuantía a derecha que ha aumentado respecto a examen previo.